TOMOGRAFÍA COMPUTADA DE TÓRAX
ANTECEDENTES CLÍNICOS: Atelectasia versus masa pulmonar.
HALLAZGOS: Tráquea y bronquios permeables. Engrosamiento bronquial bilateral y secreciones traqueobronquiales. No se observan focos de condensación ni nódulos sospechosos. Banda atelectásicas basales bilaterales mayor a izquierda. Superficies pleurales normales, sin derrame. Aorta torácica de trayecto y calibre conservado. Aorta descendente tortuosa. Tronco de la arteria pulmonar de calibre en límite de la normalidad, mide 30 mm. Corazón de tamaño normal. Prótesis valvular aórtica. Marcapasos con electrodos en aurícula, VD y VI, este último a través del seno coronario. No se observan adenopatías hiliares o mediastínicas. Estructura ósea sin lesiones destructivas o infiltrativas. Suturas metálicas esternales. Tenues imágenes cálcicas en el lumen vesicular que sugiere colelitiasis.
IMPRESIÓN DIAGNÓSTICA: Examen sin evidencias de una masa pulmonar Signos inflamatorios bronquiales. Bandas atelectásicas bilaterales mayor a izquierda. Prótesis valvular aórtica.